TC DE TÓRAX

HALLAZGOS:
Árbol traqueo-bronquial principal permeable. Leve engrosamiento bronquial. No se identifican imágenes de condensación. Nódulos sólidos de hasta 6 mm en segmento basal posterior del lóbulo inferior derecho (imagen 278) y otro de 5 mm en el segmento basal posterior del lóbulo inferior izquierdo (imagen 246), sin cambios significativos de tamaño. No se han agregado nuevos nódulos pulmonares. Leve enfisema centroacinar no confluente y mínimo paraseptal. Superficies pleurales y pericardio sin alteraciones. Pequeña hernia Bochdalek con protrusión de tejido adiposo en el aspecto posterior del hemidiafragma izquierdo, sin signos de complicación. Corazón de tamaño normal. Grandes vasos mediastínicos de trayecto y calibre normales. No se observa linfonodos mediastínicos aumentados de tamaño. Esófago dilatado con contenido líquido aéreo. No se aprecia lesiones óseas traumáticas ni destructivas en el esqueleto torácico.

IMPRESIÓN DIAGNÓSTICA:
Pequeño nódulos sólidos bilaterales de naturaleza indeterminada, estables respecto a control previo. No han aparecido nuevos nódulos pulmonares. Leve enfisema pulmonar. Dilatación esofágica. Hernia de Bochdalek izquierda.